HALLAZGOS: Artefacto de movimiento en las bases pulmonares, lo que limita la evaluación. Examen técnicamente adecuado, con buena opacificación de la arteria pulmonar y sus ramas. No se observa defectos de llene en el árbol arterial pulmonar compatibles con trombos. Tronco de la arteria pulmonar mide 30 mm de diámetro. Cámaras cardíacas con crecimiento biauricular y relación VD/VI < 1. No se observa derrame pericárdico. Calcificaciones coronarias y en el plano valvular aórtico. Reflujo del medio de contraste a venas suprahepáticas. Vasos supraaórticos de trayecto tortuoso. Origen común de ACC izquierda y tronco braquicefálico derecho como variante. En este estudio no gatillado la aorta ascendente mide 38 mm de diámetro. Ateromatosis parcialmente calcificada de vasos supraaórticos y aorta. No se observa linfonodos mediastínicos aumentados de tamaño. Superficies pleurales sin alteraciones. Vía aérea central permeable. Engrosamiento de las paredes bronquiales. Opacidades en vidrio esmerilado de distribución difusa bilateral, con discreto aspecto en mosaico, no se observan imágenes de condensación. Enfisema pulmonar centroacinar leve. En últimos cortes visibles del abdomen se identifica un aneurisma de la aorta abdominal infrarrenal parcialmente trombosado que alcanza los 30 mm, no completamente caracterizable en este estudio. Cálculo en la vesícula biliar de 17 mm. Riñón en herradura como variante. Esqueleto torácico sin lesiones de aspecto agresivo. Hemangioma del cuerpo vertebral de T9. Ensanchamiento del aspecto posterior del octavo arco costal izquierdo, de aspecto secuelar no agresivo. Fractura por aplastamiento del cuerpo vertebral de T12 y fractura antigua no consolidada del cuerpo esternal.
IMPRESIÓN DIAGNÓSTICA: Examen sin evidencia de tromboembolismo pulmonar. Signos de insuficiencia cardíaca con crecimiento biauricular. Leve dilatación de la aorta ascendente y del tronco de la arteria pulmonar. Aneurisma de la aorta abdominal infrarrenal parcialmente trombosado y visualizado, no caracterizable. Se sugiere estudio dirigido. Ateromatosis aortocoronaria y de vasos supraaórticos. Hallazgos pulmonares indeterminados para neumonía por COVID-19. Considerar este y otros diagnósticos diferenciales. Leve enfisema pulmonar. Colecistolitiasis.